INFORME DE TC DE TÓRAX
HALLAZGOS: Árbol traqueo-bronquial principal permeable. Bronquiectasias cilíndricas en el segmento anterior del LSD, LM, língula y lóbulos inferiores, sin variaciones significativas. No se observa focos de condensación. Patrón en mosaico de perfusión pulmonar bilateral compatible con atrapamiento aéreo, sin cambios. Persisten atelectasias subsegmentarias bibasales, língula y del LM sin variación. Nódulo subsólido mixto de 11 mm en el segmento basal lateral del LID, con componente sólido de 8 mm (imagen 292) y nódulo en vidrio esmerilado de 4 mm en segmento basal posterior del LID (imagen 245), se mantienen sin variaciones significativa. Ateromatosis aortocoronaria. Linfonodos mediastínicos e hiliares calcificados sin cambios. No se observan linfonodos mayores de 10 mm. Esqueleto torácico sin lesiones aspecto agresivo ni infiltrativo.
IMPRESIÓN DIAGNÓSTICA: Bronquiectasias y signos de obstrucción de la vía aérea distal. Nódulos pulmonares sin variaciones. Se sugiere controlar a los 12 meses. Resto de estudio sin variaciones significativas.